Hallazgos:
Árbol traqueo-bronquial principal permeable, con extensas bronquiectasias quísticas y varicosas bilaterales y engrosamiento de su pared sin variación significativa. Divertículo traqueal postero-lateral derecho sin cambios. Los micetomas descritos en estudios anteriores sin cambios significativos, sólo ha habido cambios de posición del contenido endoluminal. Focos de condensación y opacidades en vidrio esmerilado bilaterales, de predominio basal y más acentuadas a derecha, de similar distribución; el vidrio esmerilado basal derecho ha disminuido de densidad. El foco de condensación periférico asociado a bronquiectasias por tracción del segmento basal anteromedial del lóbulo inferior izquierdo no ha variado de tamaño respecto a último examen pero ha aumentado de tamaño desde el 2017. No se observa derrame pleural ni pericárdico. Tampoco se observa neumotórax. Vasos mediastínicos de calibre y trayecto normales. Ateromatosis aortocoronaria sin cambios. No se observan linfonodos mediastínicos de tamaño aumentado. Fractura del aspecto lateral de la 9° costilla derecha no desplazada con algunos signos de consolidación, no presente en estudio previo.

Impresión:
Bronquiectasias y micetomas bilaterales sin cambios. Disminución de densidad del vidrio esmerilado basal derecho. Foco de condensación del lóbulo inferior izquierdo, que puede ser de origen neoplásico o corresponder a neumonía organizada. Fractura de la 9° costilla derecha con signos de consolidación en evolución. Resto del estudio sin cambios significativos.